Tomografía computada de tórax
Hallazgos: Arbol tráqueo bronquial principal permeable. Tubo de traqueostomía con extremo distal a 5 cm de la carina. Secreciones en el lumen de la tráquea y bronquios principales. Condensación peribroncovascular asociada a atelectasia casi completa de la língula. No se identifican nódulos sospechosos. Mínimo enfisema paraseptal predominantemente en lóbulos superiores. Engrosamiento septal y del intersticio axial en el lóbulo superior izquierdo, sugerente de edema. Moderado derrame pleural a izquierda y leve a derecha. Pericardio sin alteraciones. Corazón de tamaño normal. Pequeño imagen lineal hipodensa a nivel de la arteria pulmonar para el lóbulo inferior derecho que impresiona de origen artefactual. Grandes vasos mediastínicos de calibre y trayecto normales. Calcificaciones parietales de aorta. Aumento de atenuación del tejido adiposo del mediastino anterior y medio, con líquido laminar. No se observa colecciones mediastínicas delimitadas. No se observa linfonodos mediastínicos aumentados de tamaño. Moderado enfisema de partes blandas cervical inferior, con tubo de drenaje en lecho operatorio. Múltiples lesiones nodulares escleroticas en cuerpos vertebrales y costillas. Lesión osteolítica en aspecto anterior que compromete la cortical adyacente de cuerpo vertebral de D6.
Impresión: Condensación y atelectasia de la língula. Moderado derrame pleural a izquierda y leve a derecha. Enfisema de partes blandas cervical inferior y aumento de densidad del tejido adiposo mediastínico, que impresionan corresponder a cambios postquirúrgicos. Múltiples lesiones óseas a nivel de cuerpos vertebrales y arcos costales según lo descrito, sugerentes de implantes secundarios.